Informe de TC de tórax

Descripción de hallazgos:
Examen técnicamente adecuado, con buena opacificación de la arteria pulmonar y sus ramas. No se observan defectos de llene del árbol arterial pulmonar compatibles con trombos. Tronco de la arteria pulmonar de 23 mm de diámetro. Cámaras cardíacas de tamaño conservado, con relación VD/VI < 1. Grandes vasos mediastínicos sin alteraciones. No se observan linfonodos mediastínicos aumentados de tamaño. Tampoco se aprecia derrame pleural ni pericárdico. Árbol traqueo-bronquial principal permeable. Pulmones adecuadamente insuflados, sin imágenes de condensación ni nódulos sospechosos. Tenue patrón reticular basal y periférico, bilateral y simétrico, sin presencia de panal. Podría corresponder a atelectasia de decúbito o estar en el contexto de enfermedad pulmonar difusa inicial. Esqueleto torácico sin evidencia de lesiones traumáticas ni destructivas. Prótesis mamaria bilateral.

Impresión:
Examen sin evidencias de tromboembolismo pulmonar.